Hallazgos:
Examen técnicamente adecuado, con buena opacificación de la arteria pulmonar y sus ramas. Defecto de llene intraluminal de rama segmentaria del segmento ápicoposterior del LSI compatible con trombo. Tronco de la arteria pulmonar de 23 mm de diámetro. Relación VD/VI igual a 1. Ambos valores en rango normal. Grandes vasos mediastínicos de calibre normal. Ateromatosis calcica intraparietal del arco aórtico y de arterias coronarias. Linfonodos mediastínicos de tamaño normal. Corazón aumentado de tamaño. No se observa derrame pericárdico. Árbol traqueo-bronquial principal permeable. Pulmones adecuadamente insuflados, sin imágenes de condensación ni nódulos. Bandas de aspecto subsegmentario basales derechas. Leve derrame pleural derecho. Signos de espondilosis dorsal.

Impresión diagnóstica:
Examen compatible con tromboembolismo pulmonar de rama segmentaria del segmento apicoposterior del LSI, sin signos de sobrecarga ventricular. Cardiomegalia. Bandas de aspecto atelectásico subsegmentarias basales derechas. Leve derrame pleural derecho. Ateromatosis calcica del arco aórtico y de arterias coronarias.